Descripción de hallazgos:
Vía aérea central permeable. Pulmones escasamente insuflados, presentando finas atelectasias en lóbulos inferiores. No observo nódulos pulmonares sospechosos. Superficies pleurales, pericardio sin alteración. Corazón y grandes vasos mediastino de calibre y trayecto normal. No hay linfoadenopatías mediastínicas, ni hiliares.

Impresión:
Sin evidencia de diseminación torácica.